Tomografía computada de tórax
Descripción de hallazgos: Aorta torácica elongada con numerosas placas ateromatosas hipodensas parcialmente calcificadas en todos sus segmentos, las cuales son algo mayores en el arco y porción descendente, con algunas de superficie irregular. Se aprecia una pequeña dilatación focal del arco aórtico inmediatamente distal al origen de la arteria subclavia izquierda, por su aspecto más lateral y caudal, que alcanza un calibre de 35 mm, con algunas placas hipodensas , con su contorno marginado por calcificaciones parietales. Los restantes segmentos de la aorta torácica son de calibre normal, no identificando imágenes sugerentes de flap de disección ni hematomas intramurales. Medidas de aorta y raíz: Segmento Medida (mm) Anillo valvular aórtico 24 x 20 Porción sinusal Máximo 37 Unión sino-tubular 29 Aorta ascendente proximal 34 Aorta ascendente distal 30 Arco aórtico transverso 27 Arco aórtico distal 26 Istmo 27 Aorta descendente 29 Aorta infradiafragmática 27 Tronco supraaórticos permeables, de configuración habitual, con placas ateromatosas mixtas algo mayores en origen de la arteria subclavia izquierda. No se observan áreas estenóticas ni flap de disección. Vasos coronarios permeables en sus segmentos proximales evaluables, con extensa calcificaciones. Tronco de la arteria pulmonar de 23 mm de diámetro. Corazón de tamaño normal. No se observan linfonodos mediastínicos aumentados de tamaño. Superficies pleurales y pericardio sin alteraciones. Árbol traqueo-bronquial principal permeable. Engrosamiento bronquial difuso. Pulmones sin imágenes de condensación. Nódulo sólido de 5 mm en el segmento lateral del lóbulo medio (imagen 195) y opacidad nodular irregular apical derecha de 10 mm (imagen 48). Opacidad nodular en vidrio esmerilado de 5 mm en segmento anteromedial del lóbulo inferior izquierdo (imagen 247). Opacidad irregular subpleural en lóbulo superior izquierdo, de aspecto atelectásico. Enfisema pulmonar paraseptal substancial y centrolobulillar algo confluente. Esqueleto torácico sin lesiones traumáticas ni destructivas evidentes.
Impresión: Leve dilatación focal del arco aórtico, que puede corresponder a secuela de una placa ulcerada. Enfermedad ateromatosa mixta aortocoronaria. Enfisema pulmonar. Pequeños nódulos pulmonares sólidos y uno subsólido de naturaleza indeterminada.